TC de tórax
Hallazgos: Raíz aórtica de morfología tricúspide, con los siguientes diámetros (en milímetros): Anillo 25 Senos 37 Unión seno tubular 30. La aorta ascendente tubular alcanza un diámetro de 38 mm. El arco aórtico presenta diámetros de 34 mm proximal, 29 mm en arco medio, y 41 mm el arco distal a nivel de emergencia la subclavia izquierda. Inmediatamente distal a la emergencia la subclavia izquierda se inicia una dilatación difusa de la aorta torácica, que alcanza un diámetro máximo de 58 mm en la aorta torácica descendente tercio medio, presentando mínima trombosis parietal inferior al 10%, la aorta descendente distales marcadamente tortuosa angulada. Ateromatosis cálcica de la pared aórtica en el arco y segmento descendente, observando pequeña ulceración de placa en cara inferior del arco. Los troncos supraaórticos son de calibre normal. Arteria pulmonar de calibre conservado. Arterias coronarias de origen convencional, con ateromatosis cálcica. Leve calcificación de la válvula aórtica. Tráquea y grandes bronquios permeables, pulmones poco insuflados, pequeñas bandas de atelectasia basales. Marcapasos con extremo distal de electrodo en la región apical del VD.
Impresión: Aneurisma que compromete el extremo distal del arco y la aorta torácica descendente según lo descrito. Ateromatosis aórtica, pequeña ulceración de placa en la cara inferior del arco. Ateromatosis coronaria, incipiente esclerosis cálcica de la válvula aórtica.